Tomografía computada de tórax

Descripción de hallazgos:
Árbol tráqueo-bronquial principal permeable. Grandes vasos mediastínicos de trayecto y calibre normal. Ateromatosis cálcica aórtica. Extenso derrame pleural izquierdo. Numerosos linfonodos aumentados de tamaño mediastínicos, paracardiacos, paravertebrales, mamarios internos y retroperitoneales de hasta 2.7 cm. Nódulos subpleurales en el lóbulo superior izquierdo de hasta 7 mm. Se observan a lo menos 3 nódulos en relación al derrame pleural, en que no es posible determinar si son de origen pleural o si corresponden a adenopatías. Corazón de tamaño normal. Fracturas costales antiguas bilaterales. Lesión osteolítica del sexto arco costal anterior izquierdo.

Impresión:
Derrame pleural izquierdo. Fracturas costales antiguas bilaterales. Lesión osteolítica del sexto arco costal anterior izquierdo.